TC DE TÓRAX
HALLAZGOS: Contraste adecuado de la arteria pulmonar y sus ramas, artefacto por movimiento respiratorio y cardíaco. No se observa defectos de llenado del árbol arterial pulmonar que sugieran trombos. Tronco de la arteria pulmonar de calibre normal, mide 25 mm. Aorta torácica permeable y de calibre normal. Corazón con discreto aumento de tamaño del VI, mínimo derrame pericárdico. No se observa derrame pleural ni adenopatías. Vía aérea principal permeable. No se observa focos de condensación ni nódulos pulmonares de carácter sospechoso. Banda atelectásica basal izquierda. Sin lesiones óseas de carácter agresivo. Útero grávido, parcialmente visible.
IMPRESIÓN: Sin evidencias de tromboembolismo pulmonar.